Informe de TC de tórax
Hallazgos: No se observan defectos de llene en el árbol arterial pulmonar . Tronco de la arteria pulmonar de 30 mm de diámetro, sin cambios. Aumento global del tamaño cardíaco, con relación VD/VI < 1. Grandes vasos mediastínicos sin alteraciones. No se observan linfonodos mediastínicos aumentados de tamaño. Leve derrame pleural derecho. Árbol traqueo-bronquial principal permeable. Focos de vidrio esmerilado parcheado, bilaterales, confluentes asociado múltiples pequeños focos condensación todos los segmentos del lóbulo superior y segmentos basales posterior y lateral del lóbulo inferior derecho. Atelectasias subsegmentarias en ambas bases Esqueleto torácico sin lesiones traumáticas ni destructivas.
Impresión: Angiotac de tórax sin evidencia de tromboembolismo pulmonar. Focos de atenuación en vidrio esmerilado y pequeños focos de condensación en lóbulo superior e inferior derechos de aspecto inflamatorio - Infecciosos. Leve dilatación del tronco de la arteria pulmonar, sin cambios con respecto a estudio previo. Cardiomegalia.